Tomografía computada de tórax
Hallazgos: Tráquea y bronquios principales permeables. Parénquima pulmonar de volumen y arquitectura normal, sin nódulos sospechosos ni áreas de consolidación. Corazón y grandes vasos de calibre y trayecto normales. No observo derrame pleural ni pericárdico. Aorta torácica de calibre normal.
Impresión: Sin hallazgos de significado patológico.